TOMOGRAFÍA COMPUTADA DE TÓRAX
HALLAZGOS: Contraste adecuado de la arteria pulmonar y sus ramas, defecto de llenado de la rama para el segmento basal anterior del lóbulo inferior derecho compatible con trombo, central, con extensión a rama subsegmentaria. Dilatación del tronco de la arteria pulmonar, mide 49 mm. Corazón globalmente aumentado de tamaño, con relación VD/VI menor de 1. Calcificaciones en los velos de la válvula aórtica y en el anillo mitral, también en las arterias coronarias. Mínima cantidad de líquido pericárdico. Derrame pleural laminar bilateral. Aorta torácica permeable, con dilatación de la porción ascendente hasta 45 mm y calcificaciones parietales. No se observaron adenopatías. Glándula tiroides aumentada de tamaño, de contornos nodulares y con calcificaciones. Vía aérea principal permeable. Pequeño traqueocele posterolateral derecho. Foco de condensación- atelectasia periférico que compromete los segmentos basales del lóbulo inferior derecho. Bandas atelectásicas bilaterales. Pequeños nodulillos centrolobulillares en el lóbulo superior derecho. Nódulo pulmonar sólido de 7 mm en el segmento anterior del lóbulo superior derecho. Patrón de atenuación en mosaico pulmonar bilateral, con menor calibre de los vasos en las áreas de menor densidad. Catéter central periférico derecho de catéter doble lumen yugular derecho con extremos en vena cava superior. Sin lesiones óseas de carácter agresivo. Moderada ascitis.
IMPRESIÓN: Tromboembolismo pulmonar de aspecto agudo segmentario derecho. Signos de hipertensión pulmonar. Cardiomegalia. Ateromatosis aortocoronaria. Dilatación de aorta ascendente. Derrame pleural laminar bilateral y mínimo derrame pericárdico. Bocio nodular. Foco de condensación - atelectasia basal derecho. Nodulillos centrolobulillares derechos, que pueden ser de origen inflamatorio o estar en contexto de hipertensión pulmonar. Nódulos sólidos del lóbulo superior derecho, de naturaleza indeterminada.